Informe de TC de tórax
Descripción de hallazgos: Árbol traqueo-bronquial principal permeable. Pulmones adecuadamente insuflados. Engrosamiento de las paredes bronquiales más evidente en los lóbulos inferiores. Múltiples nódulos en vidrio esmerilado, bilaterales, algunos con áreas de baja densidad en su interior las que son compatibles con bronquios, el mayor de los cuales mide 10 mm en el segmento superior del lóbulo inferior izquierdo. Atelectasias subsegmentarias de la base izquierda. Superficies pleurales y pericardio sin alteraciones. Corazón de tamaño normal. Grandes vasos mediastínicos de trayecto y calibre normales. Calcificaciones parietales aórticas. No se observan linfonodos mediastínicos aumentados de tamaño. Gran hernia hiatal con fondo gástrico en localización intratorácica.
Impresión: Los cambios descritos en el parénquima pulmonar pueden corresponder, en el contexto clínico adecuado, a una bronquiolitis. Considerar microaspiración.Gran hernia hiatal. Ateromatosis cálcica de la aorta.